TOMOGRAFÍA COMPUTADA DE TÓRAX

DESCRIPCIÓN DE HALLAZGOS:
Arbol traqueobronquial principal permeable. Grandes vasos mediastínicos de trayecto y calibre normal. Pulmones adecuadamente insuflados, sin imágenes de condensación. Nódulo pulmonar en el segmento posterior del lóbulo inferior derecho de 4 mm. Nódulo de 2 mm en el segmento lateral del lóbulo medio. No se observan linfonodos mediastínicos aumentados de tamaño. No se observa derrame pleural ni neumotórax. Corazón de tamaño normal. No se observa derrame pericárdico. Cálculo coraliforme renal derecho y nefrolitiasis cortical de 5 mm.

IMPRESIÓN:
Nódulos pulmonares de características indeterminadas. Litiasis coraliforme renal derecha.